Tomografía computada de tórax

Hallazgos:
Examen técnicamente adecuado, con buena opacificación de la arteria pulmonar, sus ramas, y el territorio arterial sistémico del tórax. No se observan defectos de llene en el árbol arterial pulmonar compatibles con trombos. Tronco de la arteria pulmonar de 22 mm de diámetro. Cámaras cardiacas de tamaño conservado, con relación VD/VI < 1. Grandes vasos mediastínicos sin alteraciones. La arteria bronquial derecha es prominente, energía de aspecto lateral derecho del arco aórtico, y existe una segunda rama, más pequeña que emerge de la cara anterior de la aorta descendente y también se dirigen al hilio pulmonar derecho. No se demostró colaterales sistémico pulmonares trans pleurales. No se observan linfonodos mediastínicos aumentados de tamaño. Superficies pleurales y pericardio sin alteraciones. Árbol traqueo-bronquial principal permeable. Pulmones adecuadamente insuflados, sin imágenes de condensación ni nódulos. Bronquiectasias clínicas, asociada a fenómenos de impactación mucosa y atelectasia parcial del lóbulo medio. Esqueleto torácico sin lesiones traumáticas ni infiltrativas evidentes.

Impresión:
Abundante bronquiectasias cilíndricas del lóbulo medio, asociada a atelectasia lobar cicatricial parcial. Asimetría de las arterias bronquiales con la bronquial derecha prominente.